TC de tórax

Hallazgos:
Árbol tráqueo-bronquial principal permeable. Grandes vasos mediastínicos de trayecto y calibre normal. Imágenes densas en la periferia del lóbulo superior derecho. Engrosamiento septal nodular en ambos campos pulmonares, más evidente en los lóbulos inferiores. Algunas opacidades parcheadas en vidrio esmerilado bilaterales difusas, más evidentes en los lóbulos inferiores. No hay imágenes de condensación. Nódulo de 2 mm en el segmento ápico posterior del LSI. No se observa derrame pleural. Adenopatía paraórtica de 10 mm. Corazón de tamaño normal, con leve derrame pericárdico. Hernia hiatal por deslizamiento. Lesiones líticas en la cabeza humeral derecha, 8° y 10° cuerpos vertebrales, 3° y 4° arcos costales izquierdos y 8° arco costal derecho.

Impresión:
Probables secuelas actínicas en el lóbulo superior derecho. Signos de linfangitis carcinomatosa. Nódulo pulmonar izquierdo de naturaleza indeterminada. Adenopatía mediastínica. Metástasis óseas. Hernia hiatal.